Informe de TC de tórax
Hallazgos: Tráquea y bronquios principales permeables, de calibre normal. Foco de condensación panlobar en el lóbulo medio y segmentarios extensos en lóbulos inferiores con broncograma aéreo y vidrio esmerilado adyacente. Algunos focos de vidrio esmerilado peribronquiales en lóbulos superiores. Atelectasia parcial del LM y LID. Mínima cantidad de líquido pleural derecho. Adenopatías paratraqueales bilaterales y subcarinales de hasta 11 mm. Corazón de tamaño normal. Leve derrame pericárdico. Grandes vasos mediastínicos de trayecto y calibre normal. Esqueleto torácico sin lesiones infiltrativas ni traumáticas evidentes. Incidentalmente se identifica disminución de la densidad del parénquima hepático, sugerente de esteatosis.
Impresión diagnóstica: Hallazgos descritos son compatibles con neumonía multifocal, con patrón indeterminado para neumonía por covid y plantea el diagnóstico diferencial con infección bacteriana. Mínimo derrame pleural derecho y pericárdico. Adenopatías mediastínicas. Esteatosis hepática.